TC DE TÓRAX
DESCRIPCIÓN DE HALLAZGOS: Tráquea y bronquio fuente izquierdo permeables. El bronquio fuente derecho se encuentra casi completamente obliterado e infiltrado por extensa masa pulmonar central derecha de contornos lobulados que compromete los lóbulos superior y medio, alcanza el lumen de la carina. Además la masa infiltra el hilio del lóbulo inferior derecho. Los lóbulos comprometidos presentan atelectasia del parénquima distal, engrosamiento septal nodular. Algunos focos de esmerilado centrolobulillares. La masa antes descrita se extiende al mediastino, comprometiendo el espacio subcarinal y contactando al esófago, infiltra la rama derecha de la arteria pulmonar y la vena pulmonar superior derecha. Nódulo pulmonar sólido de 7 mm en el segmento anterior del lóbulo superior izquierdo (imagen 78) y opacidad pulmonar focal subpleurales con leve retracción de la pleural en el segmento apicoposterior del mismo lóbulo, de 23 mm (imagen 77) Extenso enfisema pulmonar de predominio centrolobulillar, confluente, más evidente en lóbulos superiores. Derrame pleural laminar derecho. Corazón de tamaño normal. Discreta dilatación del tronco de la arteria pulmonar, que alcanza 30 mm. La rama izquierda y el resto de los grandes vasos mediastínicos presentan trayecto y calibre normales. Ateromatosis aortocoronaria. Adenopatías mediastínicas de hasta 18 mm en grupos paratraqueal superior e inferior derechos e hiliar derecho y subaórticos. Esqueleto torácico sin evidencia de lesiones destructivas ni traumáticas en el tórax, con discretos cambios degenerativos. Leve engrosamiento de la glándula suprarrenal derecha. Cálculos calcificados en el lumen vesicular y calcificación difusa de la pared vesicular.
IMPRESIÓN DIAGNÓSTICA: Masa de aspecto neoplásico pulmonar hiliar derecha con extensión al mediastino, según lo descrito, asociada a adenopatías mediastínicas y derrame pleural laminar ipsilateral. Nódulo y opacidad pulmonar focal del lóbulo superior izquierdo, de naturaleza indeterminada. Extenso enfisema pulmonar. Ateromatosis aortocoronaria. Colelitiasis y vesícula en porcelana. Engrosamiento suprarrenal derecho, inespecífico.